Descripción de hallazgos:
Aorta y vasos supra-aorticos de trayecto normal, presentan engrosamiento parietal difuso, más marcado en la carótida derecha, con oclusión completa de la arteria carótida común izquierda desde su origen y estenosis crítica de la carótida común derecha en su tercio distal, con flujo filiforme a este nivel. En las fases de este estudio no se demostró realce significativo de la pared vascular. Ambas arterias subclavias amplia, permeables, sin engrosamiento parietal ni otras alteraciones. Extensas calcificaciones parietales aorticas y de vasos supra-aorticos. Leve dilatación de arterias bronquiales hasta 3 mm, que se dirigen principalmente al hilio pulmonar izquierdo. El tronco de la arteria pulmonar de calibre normal (28 mm), ramas principales permeables. Venas principales del tórax sin defectos de llene, permeables. No se observa flap de disección, dilataciones aneurismáticas ni pseudoaneurismas. Corazón de tamaño normal. Extensas calcificaciones coronarias. Aumento de grosor de las paredes del VI. No se observa adenopatías mediastínicas ni hiliares. Superficies pleurales y pericardio sin alteraciones. No se observa derrame pleural. Árbol traqueo-bronquial principal permeable. Atelectasias subsegmentarias bibasales. Esqueleto torácico sin lesiones traumáticas ni infiltrativas evidentes. Catéter de drenaje ingresando por región cervical derecha, enfisema y aumento de densidad de partes blandas cervical inferior ipsilateral.

Impresión:
Oclusión de la arteria carótida común izquierda y estenosis crítica de ACC derecha, según lo descrito, asociado a segmento parietal y calcificaciones en troncos supraaórticos y arco aórtico, puede corresponder a secuelas de vasculitis o compromiso ateromatosos severos. No se demostró evidencias de actividad inflamatoria actual. Ateromatosis coronaria. Atelectasias subsegmentarias bibasales.